Informe de TC de tórax

Hallazgos:
Tráquea y bronquios principales permeables, de calibre conservado. Pulmones adecuadamente insuflados, sin imágenes de condensación. Banda atelectásica basal izquierda. No se identifican nódulos pulmonares sospechosos. Grandes vasos mediastínicos de calibre y trayecto conservado. Corazón de tamaño normal. No se observa derrame pericárdico. No se identifican linfonodos mediastínicos aumentados de tamaño. Esqueleto óseo torácico sin lesiones destructivas. Desarrollo de múltiples colaterales venosas en la región cervical, dorsal y hacia la extremidad superior derecha, lo que puede sugerir trombosis crónica subclavia.

Impresión diagnóstica:
Examen sin evidencias de compromiso intratorácico de primario conocido. Desarrollo de colaterales en los sitios descritos.